Tomografía computada de tórax

Hallazgos:
Examen técnicamente adecuado, con opacificación apropiada de la arteria pulmonar y sus ramas. No se observan defectos de llenado en la circulación arterial pulmonar compatibles con trombos. Tronco de la arteria pulmonar de calibre normal, 26 mm de diámetro. Cámaras cardiacas de tamaño conservado, con relación VD/VI < 1. Aorta y vena cava superior de calibre normal. Árbol traqueo-bronquial principal permeable. Focos de condensación parcheados, en todos los lóbulos, periféricos y perihiiares, que comprometen principalmente las bases pulmonares y se rodean de opacidades en vidrio esmerilado. Algunas densidades lineales perilobulillares, mayor hacia las bases. No se observa derrame pleural. Pericardio sin alteraciones. No se observan linfonodos mediastínicos aumentados de tamaño. Esqueleto torácico sin lesiones de aspecto agresivo. Cálculo calcificado de 7 mm en la vesícula biliar.

Impresión:
Examen sin evidencias de tromboembolismo pulmonar. Neumonía multifocal con hallazgos altamente sugerentes de COVID-19. Colecistolitiasis.